Informe de TC de tórax
Hallazgos: Válvula aórtica bicúspide. Se observan leve esclerosis valvular cálcica con score de calcio medido 28,9 UA. Corazón de tamaño normal. Leve hipertrofia ventricular. Origen normal de arterias coronarias, que evidencian ateromatosis cálcica en segmentos proximales de arterias DA y en CD Las medidas de la aorta son las siguientes: Anillo valvular aórtico 29 x 23 mm. El seno de Valsalva 43 mm Unión sino tubular 44 mm. Aorta ascendente. 52 mm Ascendente distal 32 x 24 mm. Cayado aórtico 26 x 28 mm. Itsmo aórtico 23,26 mm. Aorta descendente proximal 28 x 32 mm. Aorta descendente de distal supradiafragmática 24 x 24,6 mm. No se identifican flap de disección ni hematomas murales. Tronco vasculares supraaórticos de origen normal. Arteria pulmonar de 22 mm. Tráquea y bronquios de calibre normal, permeables. Algunas secreciones traqueobronquiales. No se identifican áreas de condensación ni lesiones nodulares pulmonares. No se observan adenopatías en mediastino. No hay evidencias de derrame pleural ni pericárdico. No se identifican lesiones óseas destructivas. Esteatosis hepática.
Impresión: Válvula aórtica bicúspide con leve esclerosis cálcica. Dilatación de la aorta ascendente y en menor medida de la raíz aórtica, sin evidencias de complicación. Ateromatosis coronaria.